TC de tórax
Descripción de hallazgos: Examen técnicamente adecuado, con buena opacificación de la arteria pulmonar y sus ramas. No se observan defectos de llene endovasculares en el árbol arterial pulmonar compatibles con trombos. Tronco de la arteria pulmonar de 25 cm de diámetro. Relación VD/VI < 1. Ambos valores en rango normal. Grandes vasos mediastínicos sin alteraciones. Linfonodos mediastínicos de tamaño límitrofes a nivel subcarinal y perihiliares izquierdos de hasta 10 mm. Corazón de tamaño normal. Superficies pleurales y pericardio sin alteraciones. Árbol traqueo-bronquial principal permeable. Pulmones adecuadamente insuflados, sin imágenes de condensación. Se observan pequeños nódulos centrolobulillares en vidrio esmerilado difusos de predominio en tercios superiores. En el aspecto posterior de ambos campos pulmonares mayor a izquierda se observan areas de vidrio esmerilado, posiblemente determinadas por hipoinsuflación. Bandas atelectasicas bibasales. Esqueleto torácico sin lesiones.
Impresión: Examen sin evidencias de tromboembolismo pulmonar. Adenopatías mediastínicas, inespecíficas. Nódulos parenquimatosos centrolobulillares en vidrio esmerilado, sugerente de bronquiolitis respiratoria, (correlacionar con antecedente de tabaquismo).